Tomografía computada de tórax

Hallazgos:
El árbol tráqueo-bronquial principal se observa permeable. Bronquiectasias cilíndricas en ambos lóbulos inferiores, lóbulo medio y língula. Aumento de grosor de las paredes bronquiales en ambos pulmones. Ambos presentan también un patrón de atenuación en mosaico, en el que las zonas de mayor transparencia presentan escasos elementos vasculares. Las estructuras vasculares mediastínicas no presentan alteraciones, salvo algunas placas calcificadas en el arco aórtico y origen de la arteria subclavia izquierda. No se observa linfonodos mediastínicos aumentados de tamaño.